Tomografía computada de tórax

Hallazgos:
Pulmones poco insuflados, con leve ascenso del hemidiafragma derecho. Opacidades parenquimatosas en el aspecto posterior de ambos campos pulmonares, mayor hacia las bases posiblemente en contexto de hipoinsuflación. No se identifican focos de condensación ni nódulo pulmonar en mayores de 6 mm. No se aprecia neumotórax con Vía aérea central principal permeable. Corazón de tamaño normal. Superficies pleurales y pericardio sin alteraciones. Grandes vasos mediastínicos de calibre conservado. Finas calcificaciones en arco aórtico. No identifico adenopatías mediastínicas. Esqueleto torácico sin lesiones agresivas. Mínimo enfisema de la pared abdominal derecha.

Impresión diagnóstica:
Leve ascenso del hemidiafragma derecho. Mínima ateromatosis aórtica. Mínimo enfisema la pared abdominal derecha, posiblemente en contexto de procedimiento reciente.